TC de tórax

Antecedentes clínicos:
TVP de extremidad inferior izquierda. Instalación de filtro vena cava.

Hallazgos:
Examen técnicamente adecuado, con buena opacificación de la arteria pulmonar y de sus ramas principales. Se observan numerosos defectos de llene central y dilatación vascular que comprometen los segmentos basal posterior y anterior y subsegmentarias basales laterales del lóbulo inferior derecho. A izquierda también se identifican trombos en la rama del lóbulo inferior que se extienden prácticamente hacia todos los segmentos basales izquierdos. Tronco de la arteria pulmonar de calibre normal, mide 20 mm. Aorta torácica de calibre normal en todos sus segmentos. Corazón de tamaño normal, con relación VD / VI conservada (menor de 1). Pericardio fino, sin derrame. No se observa derrame pleural. En parénquima pulmonar se identifican focos de condensación subpleurales en los segmentos segmento basal posterior y lateral del lóbulo inferior izquierdo, este último de densidad algo heterogénea. No se identifican nódulos pulmonares de aspecto sospechoso. No se observan adenopatías mediastínicas. Esqueleto torácico sin lesiones agresivas evidentes. Nódulos tiroideos hipodensos de hasta 7 mm.

Impresión:
Tromboembolismo pulmonar segmentario bilateral de aspecto agudo, sin signos tomográficos de sobrecarga ventricular derecha. Focos de condensación en segmentos basales de lóbulo inferior izquierdo, que dado su localización periférica pudieran corresponder a infartos pulmonares. Nódulos tiroideos.